Informe de TC de tórax

Hallazgos:
Examen técnicamente adecuado, con buena opacificación de la arteria pulmonar y sus ramas. No se observan defectos de llene en el árbol arterial pulmonar compatibles con trombos. Vía aérea principal permeable. Opacidades en vidrio esmerilado bilaterales confluentes, algunos de morfología redondeada, que comprometen todos los lóbulos pulmonares, asociados a focos de condensación, con discreto predominio en las regiones basales. No se observa derrame pleural ni neumotórax. Grandes vasos mediastínicos de calibre normal. Ateromatosis aórtica y de vasos supraaórticos. Corazón de tamaño normal. No se observa derrame pericárdico. Ateromatosis coronaria. No se identifican adenopatías. No se aprecian lesiones óseas traumáticas ni destructivas. Hígado con disminución difusa de su densidad. Esplenomegalia.

Impresión:
Examen sin evidencia de tromboembolismo pulmonar. Neumonía multifocal, con patrón altamente sugerente de COVID-19. Ateromatosis aortocoronaria y de vasos supraaórticos. Esteatosis hepática. Esplenomegalia.